TC DE TÓRAX

HALLAZGOS:
Tráquea y bronquios principales permeables. Moderado enfisema pulmonar de predominio centro lobulillar y en lóbulos superiores. Banda atelectásica del lóbulo medio. Aorta torácica con calcificación parietal y aneurisma ya descrito en la unión toraco-abdominal. Arteria pulmonar permeable y de calibre normal. Corazón de tamaño conservado. No hay alteraciones pericárdicas. Calcificaciones coronarias.

IMPRESIÓN DIAGNÓSTICA:
Enfisema pulmonar de carácter moderado, aneurisma de la unión toraco-abdominal ya descrito en angiotac contemporáneo.